TC de tórax
Descripción de hallazgos: Vía aérea principal permeable. Atelectasia de gran parte del pulmón izquierdo Derrame pleural izquierdo extenso, de atenuación líquida, sin signos de loculación, de mayor magnitud que examen previo del 28/03/2019. La pleura a izquierda presenta engrosamiento liso de forma difusa, con realce. No se observa derrame pleural derecho. Leve enfisema paraseptal. No se observan focos de condensación ni nódulos sospechosos. Opacidades en vidrio esmerilado descritas en examen previo referido, han desaparecido. Pericardio sin alteraciones. Corazón de tamaño normal. Grandes vasos mediastínicos de trayecto y calibre conservado. Placas calcificadas en paredes coronarias, aórticas y de vasos supraórticos. Adenopatías mediastínicas prevasculares izquierda de 12 mm, paracardíaca izquierda de 6 mm y retrocrural derecha de 7 mm. Esqueleto torácico sin lesiones infiltrativas evidentes. Cambios degenerativos de columna dorsal. Líquido perihepático y periesplénico. Riñones de tamaño disminuido, nódulos hipodensos renales bilaterales que pueden corresponder a quistes. Cálculo calcificado en bacinete vesicular. Pequeños quistes hepáticos hasta 4mm Múltiples linfonodos retroperitoneales de hasta 8 mm.
Impresión: Derrame pleural izquierdo extenso complicado. Adenopatías mediastínicas. Ateromatosis aortocoronaria y de vasos supraórticos Colelitiasis. Leve enfisema pulmonar.